DESCRIPCIÓN DE HALLAZGOS:
Árbol tráqueo bronquial principal permeable. Grandes vasos mediastínicos de calibre y trayecto normal, con calcificaciones en el arco aórtico. Pulmones bien insuflados con múltiples nódulos distribuidos difusamente en ambos campos pulmonares. Especialmente en los segmentos basales inferiores y apicales de los lóbulos superiores sin cambios significativos respecto a examen previo. La condensación periférica en el segmento anterior del lóbulo superior izquierdo impresiona sin cambios respecto a examen previo. Múltiples linfonodos mediastínicos y axilares sin cambios significativos respecto a examen previo. No se observa derrame pleural ni neumotórax. Corazón de tamaño normal. No se observa derrame pericárdico. Vía venosa con extremo distal en aurícula, sin cambios.

IMPRESIÓN:
Control de linfoma folicular con múltiples lesiones nodulares pulmonares y compromiso mediastínico y axilar estable respecto a examen previo.